Hallazgos:
Traquea y bronquios permeables. Se observan nódulos en los siguientes segmentos (medida previa en paréntesis). Anterior del lóbulo inferior derecho: 5.1 mm. (4.4 mm.) Lateral del lóbulo inferior derecho: 5.7 mm. (5.4 mm.) Antero medial del lóbulo inferior izquierdo: 6.4 mm. (6 mm.) Región hiliar izquierda: 8.9 mm. (6.7 mm.) Lingular superior: 4.3 mm. (4 mm.) Adenopatía de la cadena mamaria derecha, prevascular y paratraqueales presentes y sin cambios significativos. No han aparecido otras adenopatías. No se observa derrame pleural.

Impresión:
Leve aumento de tamaño de los nódulos pulmonares en control. Adenopatías mediastínicas sin variaciones.